TC de tórax
Hallazgos: Examen espirado y con importante artefacto por movimiento. Árbol traqueo-bronquial principal permeable. Engrosamiento difuso de las paredes bronquiales. Pulmones sin imágenes de condensación. Opacidades nodulares centrolobulillares bilaterales de predominio en ambos lóbulos superiores, algunas de ellas de distribución peribroncovascular perihiliar mayor a derecha. Atelectasias subsegmentarias bibasales de predominio a derecha. Leve derrame pleural izquierdo. Pericardio sin alteraciones. Corazón de tamaño normal. Grandes vasos mediastínicos elongados y de calibre normal. Placas calcificadas marginales aórticas y de troncos supraaórticos. No se observa linfonodos mediastínicos aumentados de tamaño. Esqueleto torácico sin lesiones infiltrativas evidentes. Secuelas de fracturas de arcos costales anteriores izquierdos. Aumento de la cifosis dorsal con menor altura de cuerpos vertebrales dorsales bajos. Marcada dilatación del esófago torácico en imagen de hernia hiatal. Catéter venoso central subclavio izquierdo, con extremo distal en aurícula derecha.
Impresión: Opacidades en vidrio esmerilado peribroncovasculares perihiliares bilaterales de predominio en lóbulos superiores, que pueden tener etiología inflamatoria-infecciosa entre otras posibilidades. Atelectasias bibasales de predominio derecho. Leve derrame pleural izquierdo. Ateromatosis aórtica y de troncos supraaórticos. Dilatación de esófago torácico y hernia hiatal.